TC DE TÓRAX
HALLAZGOS: Al igual que en exámenes previos hay una masa pulmonar en el lóbulo superior derecho, segmento posterior, que mide aproximadamente 4 cm, está compuesta por una región central marcadamente hipodensa, rodeada por estructuras vasculares, varias ellas ramas de la arteria pulmonar, de gran calibre, presenta algunas calcificaciones en su espesor. En el segmento basal posterior del lóbulo inferior derecho una opacidad bifurcada, de contenido hipodenso, marginada por parénquima pulmonar de menor atenuación, con apariencia característica de broncocele no ha presentado variaciones. Hay algunas bronquiectasias en el lóbulo inferior derecho. No se observa nuevas masas ni opacidades pulmonares. Tenues opacidades reticulares inespecíficas bilateral. En el mediastino no hay adenopatías, la aorta y la arteria pulmonar de calibre normal. Corazón de tamaño conservado. No observo lesiones óseas.
IMPRESIÓN: Masa del lóbulo superior derecho, estable por varios años, en coexistencia con alteraciones de la vía aérea e irrigación por arteria bronquial hipertrófica, plantea que puede tratarse de un broncocele. Broncocele del lóbulo inferior derecho. Bronquiectasias.